Tomografía computada de tórax
Hallazgos: Examen técnicamente adecuado, con buena opacificación de la arteria pulmonar y sus ramas. No se observan defectos de llene en el árbol arterial pulmonar compatibles con trombos. Tronco de la arteria pulmonar levemente dilatado, de 31 mm de diámetro. Dilatación del ventrículo derecho, con relación VD/VI > 1 y desviación del septo interventricular hacia la izquierda. Ateromatosis del arco aórtico y aorta descendente. No se observa adenopatías mediastínicas. Superficies pleurales y pericardio sin alteraciones. Árbol traqueo-bronquial principal permeable. Enfisema paraseptal sustancial bilateral, de predominio en lóbulos superiores y leve enfisema centrolobulillar. Panalización subpleural bilateral extensa mayor hacia las bases. No se observan focos de condensación ni nódulos sospechosos. No se observan lesiones óseas de aspecto agresivo. Pequeña hernia hiatal por deslizamiento. Lesión exofítica hipodensa renal derecha, pudiera corresponder a quiste.
Impresión: Examen sin evidencias de tromboembolismo pulmonar. Signos tomográficos de hipertensión pulmonar. Ateromatosis aórtica. Enfisema pulmonar asociado a enfermedad pulmonar intersticial fibrótica, con patrón de neumonía intersticial usual.